Descripción de hallazgos: Examen técnicamente adecuado, con buena opacificación de la arteria pulmonar y sus ramas. No se observa defectos de lleno en la arteria pulmonar compatibles con trombos. Tronco de la arteria pulmonar de 28 mm de diámetro. Corazón de tamaño conservado, con relación VD/VI menor a 1. Sin derrame pericárdico. Calcificaciones en arterias coronarias. Ateromatosis cálcica y no cálcica de vasos supraaórticos y aórtica. Adenopatía paratraqueal inferior derecha de 11 mm. Linfonodo hiliar izquierdo calcificado. Adenopatías axilares y retropectorales izquierdas de hasta 20 mm. Derrame pleural leve bilateral, con densidad líquida. Árbol traqueobronquial principal permeable. Enfisema centrolobulillar bilateral moderado. Atelectasia parcial de lóbulos inferiores. Nódulo pulmonar sólido de 5 mm la del segmento lateral del lóbulo medio (imagen 187). Disminución de la densidad ósea del esqueleto torácico y fractura por aplastamiento de los cuerpos vertebrales T7, T11, T12, L1 y L2, en los cuerpos vertebrales fracturados de la unión dorsolumbar se observa varias de esclerosis de márgenes mal definidos, que se extiende a los elementos posteriores vertebrales. También hay un foco esclerótico en el octavo arco costal posterior derecho. Catéter venoso derecho de inserción periférica con extremo distal en vena cava superior. Masa mamaria sólida de 24 x 35 mm retroareolar izquierda. Imagen pseudonodular sólida de 14 mm mamaria derecha.
Impresión: Examen sin evidencia tromboembolismo pulmonar. Masa mamaria izquierda de aspecto neoplásico asociada a adenopatías axilar y retropectoral ipsilateral. Enfisema pulmonar. Nódulo pulmonar del LSD, de naturaleza indeterminada Leve derrame pleural bilateral. Adenopatía paratraqueal inferior derecha, inespecífica. Múltiples fracturas por aplastamiento dorsolumbares y lesiones escleróticas vertebrales dorsolumbares y costal derecha, que puede ser de origen secundario. Ateromatosis aórtica y de vasos supraaórticos.